Informe de TC de tórax

Hallazgos:
Contraste adecuado de la arteria pulmonar y sus ramas, defecto de llenado hipodenso y dilatación en la bifurcación de las ramas de la arteria pulmonar para los segmentos basales posterior y lateral del lóbulo inferior derecho, compatible con trombo. Tronco de la arteria pulmonar de calibre normal. Aorta permeable y de calibre normal. Corazón de tamaño normal, no se observa derrame pericárdico. Derrame pleural bilateral moderado, mayor a derecha, con densidad de agua y sin signos de loculación. Drenaje subfrénico derecho. Atelectasia parcial de los lóbulos inferiores. En el espesor de la atelectasia del lóbulo inferior derecho, en el segmento basal lateral, se observa un área periférica heterogénea de base pleural hipodensa, de aproximadamente 35 mm. Vía aérea principal permeable, secreciones en el lumen de la tráquea. Leve enfisema pulmonar paraseptal. No se observa nódulos pulmonares de carácter sospechoso. Sin lesiones óseas de carácter agresivo. Catéter yugular derecho con extremo distal en vena cava superior. Aumento de tamaño de la glándula tiroides, con nódulos bilaterales.

Impresión:
Tromboembolismo pulmonar segmentario basal derecho de aspecto agudo, sin signos de sobrecarga ventricular derecha. Atelectasia parcial de lóbulos inferiores. Foco hipodenso en la atelectasia del lóbulo inferior derecho, que puede corresponder a infarto pulmonar o a neumonía. Derrame pleural bilateral moderado. Bocio nodular.